HALLAZGOS: Árbol traqueobronquial principal permeable. Pequeño traqueocele. Panalización y retículo de predominio subpleural bilateral sin un claro gradiente ápico basal. Algunas bronquiectasias y bronquiolectasias por tracción en las áreas afectadas. Nódulo espiculado en el segmento apicoposterior del lóbulo superior izquierdo; de 20 x 7 mm de diámetro, que determina retracción de la superficie pleural. Adyacente a el se observa un nódulo completamente calcificado. Enfisema paraseptal sustancial de predominio en lóbulos superiores y segmentos superiores de lóbulos inferiores. Bula en la periferia del segmento superior del lóbulo inferior de aproximadamente 10 centímetros de longitud, con un nivel hidroaéreo y pared engrosada. Corazón de tamaño normal.
IMPRESIÓN: Grandes vasos mediastínicos de calibre y trayecto habitual. Ateromatosis aórtica. Adenopatías paratraqueales inferiores derechas e hiliares. No se identifican lesiones óseas agresivas. Impresión: Enfermedad pulmonar difusa fibrosante avanzada, asociada a enfisema. Nódulo espiculado del lóbulo superior izquierdo sospechoso de malignidad. Bula en el segmento superior del lóbulo inferior izquierdo con signos sugerentes de sobreinfección. Ateromatosis coronaria y aórtica. Secuela de infarto en VI.